Tomografía computada de tórax
Hallazgos: Árbol traqueobronquial principal permeable. Grandes vasos mediastínicos de trayecto y calibre normal. Se identifica múltiples nódulos pulmonares, el mayor de ellos de 6 mm en la língula. Derrame pleural bilateral extenso. Corazón aumentado de tamaño. Ateromatosis aórtica. Múltiples linfonodos aumentados de tamaño a nivel prevascular, paratraqueal bilateral, paraaórtico, subcarinal y paravertebral bilateral.
Impresión: Nódulos pulmonares bilaterales de aspecto metastásico. Derrame pleural bilateral. Adenopatías mediastínicas. Cardiomegalia. Ateromatosis aórtica.